INFORME DE TC DE TÓRAX

HALLAZGOS:
Árbol tráqueo-bronquial principal permeable. Grandes vasos mediastínicos de trayecto y calibre normal. Calcificaciones parietales arco aórtico y en válvula aórtica. Pulmones bien insuflados, sin imágenes de condensación ni nódulos. No se observa derrame pleural. No se observa linfonodos mediastínicos aumentados de tamaño. Corazón de tamaño normal. Hernia Hiatal Osteopenia y cambios degenerativos de columna dorsal.

IMPRESIÓN:
Hernia hiatal. Ateromatosis de la aorta.